Informe de TC de tórax
Descripción de hallazgos: Árbol traqueo bronquial principal permeable. Desviación de la tráquea a derecha. Focos de condensación bilaterales, de distribución peribroncovascular, que compromete los lóbulos inferiores. Atelectasia cicatricial del lóbulo superior derecho. Bandas pleuro parenquimatosas asociadas a bronquiectasias en los lóbulos superiores, con algunas pequeñas imágenes nodulares calcificadas de aspecto cicatricial. Engrosamiento septal liso en los lóbulos inferiores. Patrón de atenuación en mosaico bilateral, con áreas de menor atenuación y disminución del calibre de los vasos. Leve derrame pleural bilateral, mayor a derecha con componente intracisural. Corazón de tamaño aumentado. Leve derrame pericárdico. Grandes vasos mediastínicos de trayecto y calibre normales. Ateromatosis cálcica del arco aórtico y aorta descendente. Ateromatosis cálcica de arterias coronarias. Linfonodos mediastínicos de hasta 10 mm. Linfonodos calcificados mediastínicos e hiliares derechos. Esqueleto torácico sin lesiones traumáticas ni destructivas.
Impresión diagnóstica: Focos de condensación de los lóbulos inferiores, que puede ser de origen inflamatorio infeccioso. Signos de edema pulmonar. Leve derrame pleural bilateral, mayor a derecha con componente intracisural. Cambios pleuro pulmonares bilaterales y atelectasia cicatricial del LSD, posiblemente secuelar post TBC. Cardiomegalia. Leve derrame pericárdico. Ateromatosis aortocoronaria.